Descripción de hallazgos:
Masa mediastínica prevascular con un componente denso de aspecto sólido e hipodensidad central sugerente de necrosis. No ha variado de tamaño en ejes mayores, sin embargo se aprecia un aumento del componente sólido nodular en su polo superior, que medía 1.4 cm aproximadamente en control previo y actualmente mide 2 cm. La adenopatía aortopulmonar que medía 15 mm de eje transverso, no ha variado significativamente de tamaño y actualmente 1.37. El nódulo del lóbulo superior izquierdo no ha variado (aproximadamente 3.4 mm). No se han sumado otros nódulos pulmonares. No se observa derrame pleural. Silueta cardíaca de tamaño normal. Árbol traqueo bronquial principal permeable. Catéter de quimioterapia con su extremo distal en vena cava superior.

Impresión:
Control de Ca de ovario, sin cambios significativos en el tamaño de las adenopatías mediastínicas y el nódulo pulmonar. Discreto aumento del componente sólido de la masa mediastínica prevascular.